Tomografía computada de tórax
Hallazgos: Árbol traqueo-bronquial principal permeable. Cambios postquirúrgicos y material de sutura en mediastino, pericardio y língula. Disminución de volumen del hemitórax izquierdo con ascenso de la cúpula diafragmática y desplazamiento del mediastino. Atelectasias subsegmentarias en língula y del lóbulo inferior izquierdo, que no han variado. Parénquima pulmonar sin imágenes de condensación. No han aparecido nódulos sospechosos. Superficie pleural sin alteraciones. No se observa derrame pericárdico. La pequeña imagen nodular (menor de 10 mm) con densidad de partes blandas en el aspecto anterior del arco aórtico no muestra cambios respecto estudio previo. Adyacente se observa aumento de atenuación del tejido adiposo, que tampoco ha variado significativamente y que posiblemente corresponde a cambios fibróticos postquirúrgicos. Corazón de tamaño normal, desplazado a izquierda, contacta la pared anterior del hemitórax izquierdo. Tronco de la arteria pulmonar de calibre conservado. Grandes vasos mediastínicos de calibre normal. No se aprecian adenopatías mediastínicas. No se observan lesiones óseas destructivas evidentes en esqueleto torácico. Reservorio de quimioterapia pectoral derecho con extremo distal del catéter en vena cava superior.
Impresión: Estudio sin evidencias de recidiva de neoplasia conocida. Cambios postquirúrgicos en mediastino - pericardio. Ascenso del hemidiafragma izquierdo. Imagen nodular en mediastino anterior, sin cambios respecto a serie de estudios previos. Resto del estudio sin nuevos hallazgos.